Informe de TC de tórax

Descripción de hallazgos:
Árbol traqueo-bronquial principal permeable. No se observa imágenes de condensación. No se observan nódulos sospechosos. Persiste el nódulo cisural izquierdo, sin cambios. Superficies pleurales y pericardio sin alteraciones. Corazón de tamaño normal. Grandes vasos mediastínicos de trayecto y calibre normales. No se observan linfonodos mediastínicos aumentados de tamaño. Espondilosis de columna dorsal. Esqueleto torácico sin lesiones traumáticas ni infiltrativas evidentes. Reservorio de quimioterapia con su extremo distal en aurícula derecha.

Impresión diagnóstica:
Examen sin evidencia de diseminación torácica de su enfermedad de base.